TC de tórax

Hallazgos:
Árbol traqueo-bronquial principal permeable. Enfisema pulmonar paraseptal y centrolobulillar sin cambios respecto a estudio previo. Persisten imágenes quísticas en las bases pulmonares y han aumentado en forma importante las bronquiectasias y bronquiolectasias por tracción de los lóbulos inferiores, lóbulo superior derecho, segmento lateral del lóbulo medio y língula. Similar extensión del compromiso pulmonar, predominando actualmente la apariencia en “empedrado” y aparición de retículo intralobulillar, asociado a disminución de volumen del lóbulo superior derecho. No se observa focos de condensación. Superficies pleurales y pericardio sin alteraciones. Corazón aumentado de tamaño a expensas de cavidades derechas. Dilatación de la aorta ascendente, de 44 mm. Ateromatosis coronaria, aórtica y de troncos supraaórticos. Dilatación del tronco de la arteria pulmonar, mayor que en estudio previo, alcanzando un diámetro de 36 mm. Linfonodos mediastínicos derechos y subcarinales aumentados de tamaño, sin cambios respecto a estudio previo. Esqueleto torácico sin lesiones de aspecto agresivo. Cálculos calcificados en el lumen vesicular. Hernia hiatal por deslizamiento, con fondo gástrico ascendido el tórax.

Impresión:
Similar extensión del vidrio esmerilado y progresión de los cambios fibróticos pulmonares bilaterales. Signos de hipertensión pulmonar. Enfisema pulmonar. Adenopatías mediastínicas. Hernia hiatal. Colelitiasis. Ateromatosis aortocoronaria. Dilatación de aorta ascendente.